TC DE TÓRAX

HALLAZGOS:
Árbol tráqueo-bronquial principal permeable. Bandas atelectásicas en segmentos basales en lóbulo inferior izquierdo. Pequeña área de atenuación en mosaico de lóbulo inferior derecho, presente examen previo. De los lóbulos descritos en el examen previo sólo persiste un pequeño nódulo de 3 mm en el segmento basal anterior del lóbulo inferior derecho (imagen 105), sin cambios. Corazón de tamaño normal. Ateromatosis aórtica. Tronco de la arteria pulmonar de 32 mm. Resto de los grandes vasos mediastínicos de trayecto y calibre normal. Linfonodo retrocrural derecho de 18 mm (medía 13 mm) Nódulo tiroideo de 20 mm en el lóbulo izquierdo de similar tamaño que en examen previo. Pequeña hernia hiatal por deslizamiento. Esqueleto torácico sin lesiones traumáticas ni destructivas.

IMPRESIÓN DIAGNÓSTICA:
Aumento de tamaño de adenopatía retrocrural derecha. Pequeño nódulo pulmonar derecho de naturaleza indeterminada, sin cambios y desaparición de los restantes nódulos pulmonares. Dilatación del tronco de la arteria pulmonar, puede estar en contexto de hipertensión pulmonar. Ateromatosis aórtica. Nódulo tiroideo izquierdo.